TC de tórax
Hallazgos: Adecuada opacificación de la arteria pulmonar y sus ramas. No se aprecian defectos de llenado que sugieran trombos. Tronco de la arteria pulmonar de calibre normal. Relación VD / VI menor de 1. Restantes grandes vasos del mediastino de calibre normal. Ateromatosis aórtica. No se identifican adenopatías mediastínicas. No hay derrame pleural ni pericárdico. Vía aérea principal permeable. No se observan focos de condensación ni nódulos de aspecto sospechoso. Atelectasias subsegmentarias bibasales.
Impresión diagnóstica: Examen sin evidencias de tromboembolismo pulmonar. Ateromatosis aórtica.